TC de tórax

Hallazgos:
Examen técnicamente adecuado, con buena opacificación de la arteria pulmonar y sus ramas. No se observan defectos de llene en la arteria pulmonar y sus ramas compatibles con trombos. Tronco de la arteria pulmonar de 27 mm de diámetro. Corazón de tamaño aumentado, con relación VD/VI < 1. Prótesis valvular mitral y calcificaciones en el plano valvular aórtico. Grandes vasos mediastínicos de trayecto y calibre conservado. Ateromatosis aórtica, coronaria y de vasos supraaórticos. No se observan linfonodos mediastínicos aumentados de tamaño. No se observa derrame pleural ni pericárdico. Árbol traqueo-bronquial principal permeable. Artefacto de movimiento en bases que limita la evaluación del parénquima. No se observa imágenes de condensación ni nódulos mayores de 5 mm. Atelectasias subsegmentarias en lóbulos inferiores, medio y língula. Esqueleto torácico sin lesiones traumáticas recientes ni destructivas evidentes. Reservorio de quimioterapia localizado en región pectoral izquierda, con catéter con extremo distal en vena cava superior. Marcapasos en región pectoral derecha, con cables continuos y electrodos localizados en orejuela y ventrículo derecho. Fractura de primer asa de alambre de esternotomía en sentido caudo-cefálico.

Impresión diagnóstica:
Examen sin evidencia de tromboembolismo pulmonar. Leve cardiomegalia. Ateromatosis aórtica, coronaria y de vasos supraaórticos.